Hallazgos: Árbol traqueo bronquial permeable. Resolución de la condensación ubicada en el segmento lingular descrita previamente, solo representada por una banda atelectásica. No se observan nuevas imágenes de condensación. Los nodulos basales del LII se han resuelto o han disminuido de tamaño, solo persiste nodulo de 4 mm en el segmento basal lateral del lóbulo inferior izquierdo. Actualmente no se visualiza nódulo pulmonar descrito previamente en el segmento medial del lóbulo medio. Superficies pleurales y pericardio sin alteraciones. Corazón de tamaño normal. La aorta ascendente mide 40 mm y la descendente 29 mm de diámetro. El tronco de la arteria pulmonar mide 25 mm. No se observan linfonodos mediastínicos aumentados de tamaño. Pequeño nódulo en la glándula suprarrenal derecha de naturaleza indeterminada. Signos degenerativos en columna dorsal.
Impresión: Resolución completa de condensación LSI, Banda atelectásica lingular residual. Leve dilatación de aorta ascendente. Nódulos pulmonares de naturaleza indeterminada.